TC de tórax
Hallazgos: Cáncer pulmonar etapa IV. No se cuenta con exámenes previos. Hallazgos. Tráquea permeable. Bronquiectasias cilíndricas y varicosas en el lóbulo superior derecho. Extensas condensaciones que comprometen casi la totalidad del lóbulo inferior derecho y gran parte del lóbulo inferior izquierdo, la del lado derecho presenta áreas hipodensas de morfología geográfica en su espesor. También hay algunos focos de relleno alveolar y vidrio esmerilado peribroncovasculares y periféricos en los lóbulos superiores y segmento medial del lóbulo medio. Leve enfisema pulmonar paraseptal. Derrame pleural derecho moderado e izquierdo leve. Grandes vasos mediastínicos permeables. El tronco arteria pulmonar mide 30 mm. Linfonodos mediastínicos de hasta 11 mm en el grupo paratraqueal inferior derecho. Reservorio de quimioterapia en tejido subcutáneo de la pared torácica anterior derecha, con extremo de catéter en vena cava superior. Catéter central izquierdo con extremo distal también en vena cava superior. Sonda enteral avanzada a abdomen. No se observa lesiones óseas de carácter agresivo.
Impresión: Condensaciones bilaterales, con mayor compromiso del lóbulo inferior derecho, que pueden ser de origen neoplásico. Las áreas de vidrio esmerilado pudieran represntar cuadro inflamatorio sobreagregado. Derrame pleural bilateral mayor a derecha. Adenopatías mediastínicas.